Tomografía computada de tórax

Hallazgos:
Árbol tráqueo-bronquial principal permeable. Escasa secreción mucosa en la traquea. Aorta ascendente de 24 mm de diámetro, aorta descendente de 22 mm de diámetro, tronco de la arteria pulmonar de 21 mm de diámetro. Todos valores en rango normal. Dilatación de arterias bronquiales que alcanzan un diámetro de hasta 3 mm. Densidades en vidrio esmerilado de distribución peribronquial en la língula, asociado a bronquiectasias cilíndricas y varicosas en estos segmentos y disminución de volumen. También hay bronquiectasias y disminución de volumen en el segmento medial del lóbulo medio. Atelectasia pasiva subsegmentaria en el segmento posterior del LID. Superficies pleurales normales. Linfonodos mediastínicos de tamaño normal. Corazón de tamaño normal. Pequeña hernia hiatal por deslizamiento. Lesión lítica con aspecto de hemangioma en el cuerpo vertebral T11.

Impresión:
Bronquiectasias en el lóbulo medio y língula con signos de leve sangramiento. Dilatación de arterias bronquiales. Hemangioma en el cuerpo vertebral T11.